TC DE TÓRAX
HALLAZGOS: Vía aérea central permeable. Engrosamiento peribronquial de predominio en lóbulo medio y ambos lóbulos inferiores. Múltiples nódulos centrolobulillares, algunos con configuración en árbol en brote, distribuidos en todos los lóbulos pulmonares, de predominio en lóbulo medio, língula y segmentos basales bilaterales. Área de vidrio esmerilado en el apical del lóbulo superior derecho y pequeño foco de condensación en segmento anterior del lóbulo superior izquierdo. Superficies pleurales sin alteraciones. Corazón de tamaño normal. No se observa derrame pericárdico. Grandes vasos mediastínicos de trayecto y calibre normales. Adenopatía paratraqueal inferior derecha 12 mm, infracarinal de 13 mm, e hiliares bilaterales de hasta 13 mm, aspecto reactivo. No se observa lesiones óseas destructivas. Cambios degenerativos de la columna dorsal. Disminución de la densidad hepática forma difusa.
IMPRESIÓN: Signos de bronquiolitis infecciosa bilateral, de predominio en lóbulos inferiores y medio, asociado a adenopatías mediastínicas e hiliares, de aspecto reactivo. Esteatosis hepática difusa.